TC DE TÓRAX

DESCRIPCIÓN DE HALLAZGOS:
Vía aérea principal permeable. Grandes vasos mediastínicos de trayecto y calibre normales. Ateromatosis cálcica a nivel de arco aórtico, aorta descendente, subclavia izquierda y coronaria. Pulmones adecuadamente insuflados. No se observa imágenes de condensación. Los nódulos pulmonares en el lóbulo inferior izquierdo, descritos en examen previo, principalmente el de mayor tamaño en el segmento basal posterior, no presentan cambios significativos de tamaño. El nódulo poligonal descrito en el lóbulo superior derecho, persiste de similares características y tamaño. No han aparecido otros nódulos pulmonares. No se observa derrame pleural ni neumotórax. Corazón de tamaño normal. No se observa linfonodos mediastínicos ni hiliares aumentados de tamaño. Tiroides levemente aumentada de tamaño.

IMPRESIÓN:
Control de nódulos pulmonares bilaterales sin cambios significativos respecto a examen previo. Ateromatosis aortocoronaria.